TOMOGRAFÍA COMPUTADA DE TÓRAX

HALLAZGOS:
Árbol traqueo-bronquial principal permeable. No se observan imágenes de condensación ni nódulos mayores de 5 mm. Mínimo enfisema centrolobulillar. No se observa derrame pleural ni pericárdico. Corazón de tamaño normal. Grandes vasos mediastínicos de trayecto y calibre normales. No se observa linfonodos mediastínicos aumentados de tamaño. Hernia hiatal deslizamiento, con ascenso de parte del fondo gástrico y tejido adiposo. Esqueleto torácico sin lesiones óseas traumáticas ni destructivas evidentes.

IMPRESIÓN:
Sin evidencias de diseminación torácica. Hernia hiatal. Mínimo enfisema pulmonar.